INFORME DE TC DE TÓRAX

HALLAZGOS:
Vía aérea central permeable, de calibre normal. Ha disminuido la densidad en vidrio esmerilado, en el campo pulmonar izquierdo, persistiendo focos peribronquiales de relleno alveolar en ambos campos mayor a izquierda. Innumerables nódulos pulmonares en ambos campos, los que no muestran variaciones significativas al comparar con estudio previo. La colección pleural derecha de gas, con paredes engrosadas y elementos densos permanece de similar volumen que en estudio previo, hay un trayecto fistuloso de gas que comunica esta cavidad pleural, con el tejido celular subcutáneo en los cuadrantes inferiores de la mama derecha. La aorta y arteria pulmonar se ven permeables, de calibre conservado. Corazón de tamaño normal. Vía venosa central subyugular derecha con extremo distal en aurícula derecha. Adenopatías mediastínicas paratraqueales superiores, inferior y subcarinales.

IMPRESIÓN:
Control de neoplasia diseminada, que muestra una disminución del componente en vidrio esmerilado en campo pulmonar izquierdo, persisten numerosas lesiones nodulares en ambos campos. La colección hidroaérea del campo derecho permanece estable en tamaño, no hay variaciones en la imagen con aspecto de cuerpo extraño en la cavidad pleural inferior derecha.